TC de tórax

Hallazgos:
Adecuado contraste en arterias pulmonares. Arteria pulmonar de calibre conservado. Pequeño defecto de llene en bifurcación de arteria segmentaria anterior del lobulo superior derecho y rama subsegmentaria basal posterior derecha, compatibles con trombos. Relación de cámaras ventriculares derecha/izquierda menor a 1. Árbol tráqueo-bronquial principal permeable. Aorta de calibre normal, con placas de ateroma calcificadas. Pulmones bien insuflados, sin sombras de condensación. Nódulo de 3mm en el segmento posterior basal del lóbulo inferior izquierdo. Bandas atelectásicas bibasales posteriores No se observa derrame pleural. No se observa linfonodos mediastínicos aumentados de tamaño. Corazón de tamaño normal. Aumento difuso de la glandula tiroidea.

Impresión:
Trombos en ramas segmentarias y subsegmentarias, Nódulo pulmonar de aspecto indeterminado. Bandas atelectásicas bibasales posteriores.